TC de tórax
Hallazgos: Han regresado las opacidades de relleno alveolar y en vidrio esmerilado en los lóbulos superiores y gran parte de las visualizadas en el lóbulo inferior izquierdo. Persiste derrame pleural bilateral de leve a moderada cuantía y condensación de ambos lóbulos inferiores asociadas al derrame, mayor a derecha. Grandes vasos de calibre y configuración normal. Tubo traqueal insinuado en el bronquio fuente derecho. Vía venosa en vena cava. Linfonodos mediastínicos de tamaño normal.
Impresión: Disminución del compromiso pulmonar visualizado en examen previo. Derrame pleural bilateral asociado a condensación basal. Tubo de traqueal insinuado en bronquio fuente derecho.